Hallazgos: Vía aérea principal permeable. No se observa focos de condensación o nódulos de morfología sospechosa. Grandes vasos mediastínicos permeables y de calibre normal. Corazón de tamaño normal, no se observa derrame pericárdico. Superficie pleural lisa, sin derrame. Linfonodos hiliares y mediastínicos normales. No se observa lesiones óseas destructivas.
Impresión: Sin hallazgos patológicos.